Informe de TC de tórax
Antecedentes clínicos: Exposición al sílice.
Hallazgos: Tráquea y bronquios permeables. Leve engrosamiento bronquial y secreciones endobronquiales. Parénquima pulmonar de estructura conservada, sin focos de condensación. No se identifican nódulos o micronódulos pulmonares. Discreta irregularidad de la superficie pleural superior derecha, inespecífica. Superficies pleurales normales. Aorta torácica y arteria pulmonar de calibre conservado. Corazón de tamaño normal. Linfonodos mediastínicos e hiliares sin alteraciones. Estructura ósea sin lesiones destructivas o infiltrativas.
Impresión: Examen sin evidencias de silicosis. Signos inflamatorios bronquiales leves.